Descripción de hallazgos: Nódulo endobronquial polipoideo, que obstruye parcialmente el lumen del bronquio intermedio, dependiente de la pared anterior, presenta densidad de partes blandas. También hay imágenes nodulares en el lumen del bronquio segmentario lateral del lóbulo medio. El resto de la vía aérea principal está permeable. Leve dilatación bronquial cilíndrica del lóbulo medio, el que presenta menor densidad de lo normal y menor número de estructuras vasculares. Focos de condensación parcheados asociado a áreas de vidrio esmerilado que comprometen todo el pulmón izquierdo y lóbulo superior derecho. Múltiples nódulos pulmonares derechos distribuidos al azar, el mayor mide 19 mm en el segmento apical del lóbulo superior derecho. Superficie pleural y pericardio sin alteraciones. Corazón de tamaño normal. Calcificaciones coronarias. Aorta ascendente de calibre aumentado, mide 40 mm, con calcificaciones parietales. Tronco de la arteria pulmonar de calibre aumentado, mide 33 mm. Linfonodos subcarinal e hiliar derecho que miden 29 mm y 18 mm respectivamente. Esqueleto torácico sin lesiones traumáticas ni destructivas. Clips de colecistectomia. Calcificaciones en el seno renal izquierdo.
Impresión diagnóstica: Hallazgos compatibles con neumonía multifocal. Múltiples nódulos pulmonares, compatibles con metástasis. Nódulo endobronquial en bronquio intermedio y bronquios segmentarios del lóbulo medio, posiblemente de origen neoplásico. Ateromatosis aortocoronaria. Tronco de arteria pulmonar de calibre aumentado. Adenopatías mediastínicas.